Tomografía computada de tórax
Descripción de hallazgos: En el presente control el tubo traqueal se encuentra con extremo distal insinuado en el bronquio fuente derecho, y el cuff posicionado aproximadamente a nivel de la solución de continuidad descrito anteriormente. En el presente control no se delimita solución de continuidad que fue descrita en la tráquea, pues no hay paso de gas desde el lumen hacia los tejidos mediastínicos, hay un área mal delimitada con densidad de partes blandas que debe corresponder al sitio de lesión. Ha disminuido significativamente tanto el neumomediastino como el enfisema de las partes blandas del tórax. Vía venosa central con extremo distal en vena cava superior. Aorta y arteria pulmonar de calibre normal. Corazón de tamaño conservado. Persisten múltiples focos de consolidación en el parénquima pulmonar con broncograma aéreo, predominando en lóbulos inferiores. Elevación de ambos hemidiafragmas mayor a derecha. No observo derrame pleural ni neumotórax. Sonda enteral por esófago torácico con extremo distal dirigido al abdomen. Resto sin variación.
Impresión: Control de lesión traqueal, en que ya no se demuestra fuga de gas hacia el mediastino. Ha disminuido el enfisema de partes blandas del tórax. Persisten múltiples focos de consolidación sugerentes de una neumonia multifocal. Elevación del hemidiafragma derecho.